Hallazgos: Arteria pulmonar así como sus ramas derecha e izquierda permeable, de calibre conservado. No se observa defecto de llene sugerentes de trombo en arteria pulmonar ni ramas principales. Arteria pulmonar a nivel de la bifurcación 2,8 cm. Aorta torácica y ramas principales permeables. Corazón de forma y tamaño normales. Líquido laminar en el aspecto anterior pericárdico. Pulmones regularmente insuflados. No se observa focos de condensación. Atelectasias lineales bi basales. Mediastino sin alteraciones evidentes. Calcificaciones de arterias coronarias. Alambre de Cerclaje esternal.
Impresión: Examen sin evidencias de trombo embolismo pulmonar. Bandas atelectásicas bi basales lineales.